Descripción de hallazgos:
Examen con buena opacificación de la arteria pulmonar y sus ramas, pero con artefacto de movimiento que lo limita técnicamente.. Se observan múltiples defectos de llene centrales de ramas lobares, segmentarias y subsegmentarias de ambos pulmones. En este estudio con artefacto de movimiento el tronco de la arteria pulmonar mide entre 29 y 30 mm de diámetro. La aorta ascendente mide 33 mm. Cámaras cardiacas de tamaño conservado, con relación VD/VI < 1. Derrame pericárdico de leve cuantía. Grandes vasos mediastínicos sin alteraciones. No se observan linfonodos mediastínicos aumentados de tamaño. Árbol traqueo-bronquial principal permeable. Pulmones hipoinsuflados, sin imágenes de condensación ni nódulos de aspecto sospechoso. Hacia el ápice izquierdo se observa un engrosamiento pleural de aspecto secuelar. Banda atelectásica del lóbulo inferior izquierdo. Cuerpo vertebral de T8 de aspecto en enrejado, con trabéculas gruesas, compatible con un hemangioma.

Impresión:
Signos de tromboembolismo pulmonar bilateral, sin signos categóricos de sobrecarga en este estudio técnicamente limitado por artefacto de movimiento.